INFORME DE TC DE TÓRAX

HALLAZGOS:
Árbol traqueo-bronquial principal permeable. Leve engrosamiento de las paredes bronquiales. Estabilidad de los nódulos pulmonares bilaterales. Los de mayor tamaño se ubican en el segmento apicoposterior del lóbulo superior izquierdo de 4 mm (imagen 49) y en el segmento basal lateral del lóbulo inferior derecho de 7 mm (imagen 286). No han aparecido otros nódulos. Se ha resuelto la opacidad en vidrio esmerilado y áreas de relleno alveolar del lóbulo inferior izquierdo. Superficies pleurales sin alteraciones. Corazón de tamaño normal. No se observa derrame pericárdico. Grandes vasos mediastínicos de calibre y trayecto normales. No se observa adenopatías mediastínicas, hiliares ni axilares. No se observa lesiones óseas traumáticas ni infiltrativas evidentes.

IMPRESIÓN DIAGNÓSTICA:
Estabilidad de los nódulos pulmonares bilaterales. Resolución de la opacidad en vidrio esmerilado y de los focos de relleno alveolar del lóbulo inferior izquierdo.